Informe de TC de tórax
Descripción de hallazgos: Árbol tráqueo-bronquial principal permeable. Grandes vasos mediastínicos de trayecto y calibre normales. Enfisema pulmonar. Masa lingular de 7.5 x 6.0 x 5.5 cm de diámetro mayor, homogénea de contornos lobulados algo espiculados, que ocluye bronquios segmentario de língula y que contacta pleura . Nódulo sólido en segmento basal posterior izquierdo de 11 mm, de ubicación subpleural y de contornos definidos. Múltiples imágenes de enfisema centrolobulillar bilaterales. No se observa derrame pleural. Múltiples adenopatías cervicales, mediastínicos e hiliares izquierdos . Corazón de tamaño normal. Nódulos escleróticos de 8 mm en cuerpos de T10 y L1, de contornos definidos. Lesión focal hepática de 3.1 cm.
Impresión: Masa pulmonar izquierda de aspecto neoplásico. Nódulo sólido pulmonar inferior izquierdo, probablemente implante secundario. Adenopatías multiples hiliares, medistícas y cervicales. Lesiones escleróticas de cuerpos vertebrales T10 y L1 de caracter indeterminado. Lesión focal hepático.